Tomografía computada de tórax

Hallazgos:
Examen técnicamente adecuado, con buena opacificación de la arteria pulmonar y sus ramas. Múltiples defectos de llenado en ramas arteriales pulmonares hacia el lóbulo inferior y medio del hemotórax derecho y hacia segmento basales del lóbulo inferior izquierdo, compatibles con trombos. Tronco de la arteria pulmonar de 27 mm de diámetro. Cámaras cardiacas de tamaño conservado, con relación VD/VI < 1. Grandes vasos mediastínicos sin alteraciones. No se observan linfonodos mediastínicos aumentados de tamaño. Superficies pleurales y pericardio sin alteraciones. Árbol traqueo-bronquial principal permeable. Pulmones adecuadamente insuflados, opacidades parenquimatosas basales izquierdas y banda atelectásica basal derecha. Esqueleto torácico sin lesiones.

Impresión diagnóstica:
Tromboembolía pulmonar bilateral con compromiso lobar medio e inerior derecho y segmentario basal posterior, lateral y anteromedial izquierdos.